Descripción de hallazgos: Árbol traqueo-bronquial principal permeable. No se observa imágenes de condensación. Trazas de enfisema centrolobulillar. Persiste el nódulo en vidrio esmerilado en el segmento superior del lóbulo inferior izquierdo (imagen 137) de 7 mm, medido al mismo nivel en ambos exámenes. No han aparecido otros nódulos. Se han resuelto las opacidades en vidrio esmerilado en el segmento basal anteromedial del lóbulo inferior izquierdo. Superficies pleurales y pericardio sin alteraciones. Corazón de tamaño normal. Grandes vasos mediastínicos de calibre conservado. No se observan adenopatías mediastínicas, hiliares ni axilares. Esqueleto torácico sin lesiones óseas de aspecto agresivo. Espondilosis dorsal.
Impresión diagnóstica: Nódulo pulmonar subsólido sin cambios significativos.